Tomografía computada de tórax

Antecedentes:
Control de nódulo pulmonar.

Descripción de hallazgos:
Tráquea y bronquios permeables. Parénquima: nódulo calcificado de 2-3 mm en el lóbulo inferior izquierdo. También se observan otros nódulos calcificados bilaterales escasos. Pleura normal. Aorta dilatada en la porción ascendente, mide hasta 44 mm. El cayado mide 37 mm y la aorta descendente proximal 36 mm. Arteria de pulmonar de calibre conservado. Corazón con prominencia en el VI. Linfonodos mediastínicos e hiliares de tamaño normal. Esófago sin alteraciones. Estructura ósea: hemangioma de cuerpo vertebral. Pared torácica sin hallazgos.

Impresión:
Pequeños granulomas calcificados bilaterales. Dilatación de aorta ascendente.